INFORME DE TC DE TÓRAX
ANTECEDENTES CLÍNICOS: Observación tromboembolismo pulmonar.
HALLAZGOS: Se obtuvo adecuada opacificación de la arteria pulmonar y sus ramas hasta el nivel segmentario, las que demuestran calibre normal, contornos regulares, sin evidencias de tromboembolismo pulmonar. Vía aérea permeable. Corazón de configuración normal. No se observa derrame pericárdico. Relación VD / VI es menor a 1. No hay adenopatías hiliares ni mediastínicas. Pulmones de volumen y arquitectura conservada. No se observa foco de condensación, masas ni nódulos sólido no calcificado de carácter sospechoso. No hay derrame pleural ni neumotórax. Compromiso degenerativo de la columna dorsal.
IMPRESIÓN DIAGNÓSTICA: Examen sin evidencias de tromboembolismo pulmonar.